Hallazgos: Tráquea y bronquios principales permeables. Pulmones adecuadamente insuflados. No se observan focos de condensación. Enfisema difuso paraseptal y centrolobulillar. Quistes bilaterales, el mayor mide 16 mm en segmento ántero-medial basal del lóbulo inferior izquierdo. Algunas atelectasias basales izquierdas. En segmento posterior basal del lóbulo inferior izquierdo se observa adyacente a la pleura un foco de fibrosis con enfisema adyacente. No se observan imágenes nodulares. Pleura y pericardio de aspecto normal. Corazón de tamaño normal. Calcificaciones en arterias coronarias. Grandes vasos mediastinales de calibre y trayecto normal. Calcificaciones parietales en aorta y arteria subclavia derecha. Linfonodos mediastínicos e hiliares de aspecto y tamaño normal, presentando calcificaciones periféricas, algunos linfonodos ubicados en estación 7 y 11 L. Esqueleto torácico sin lesiones traumáticas ni infiltrativas evidentes. Esteatosis hepática difusa.
Impresión: Enfisema pulmonar paraseptal y centrolobulillar difuso. Ateromatosis aórtica y coronaria.